INFORME DE TC DE TÓRAX
HALLAZGOS: Tráquea y bronquios principales permeables y de calibre normal. En el parénquima pulmonar se observa múltiples nódulos de distintos tamaño, distribuidos al azar, compatibles con metástasis. Se definen 5 de ellos, uno ubicado en el segmento superior del lóbulo inferior derecho de 1 cm, otro en el segmento lateral del lóbulo inferior también de 1 cm, otro ubicado en segmento lateral del lóbulo medio adyacente a la cisura de 1,4 cm, un nódulo sub pleural en la língula de 1,4 cm y un nódulo en el segmento posterior del lóbulo inferior izquierdo de 2,3 cm. En el segmento posterior del lóbulo inferior derecho se observa un conglomerado de estos nódulos, confluentes. No se observan focos de condensación ni signos de linfangitis. Cambios cicatriciales en el segmento ápico posterior del lóbulo superior izquierdo. Superficies pleurales normales. Grandes vasos de configuración y calibre conservado. Ateromatosis aórtica. Corazón de tamaño normal. No se observan linfonodos hiliares o mediastínicos aumentados de tamaño.
IMPRESIÓN: Metástasis pulmonares múltiples. Ateromatosis aórtica.